TOMOGRAFÍA COMPUTADA DE TÓRAX

HALLAZGOS:
Arbol traqueobronquial principal permeable. Grandes vasos mediastínicos de calibre y trayecto normal. Pulmones adecuadamente insuflados sin imágenes de condensación. Se identifican dos nódulos de 2 mm en el segmento lateral del lóbulo inferior izquierdo. Nódulo de 3 mm en relación a cisura izquierda. No se identifican linfonodos mediastínicos aumentados de tamaño. No se observa derrame pleural ni neumotórax. Corazón de tamaño normal. No se observa derrame pericárdico.

IMPRESIÓN DIAGNÓSTICA:
Dos pequeños nódulos pulmonares en el segmento lateral del lóbulo inferior izquierdo de características indeterminadas. Nódulo pulmonar en relación a la cisura izquierda, de características benignas.